INFORME DE TC DE TÓRAX
DESCRIPCIÓN DE HALLAZGOS: Aorta torácica de calibre y trayecto conservados en todos sus segmentos. Su porción sinusal mide 39 mm, la unión sinotubular 30 mm y la aorta ascendente proximal 28 mm. No se observan flaps de disección, hematoma intramural ni úlcera penetrante. Endoprótesis a nivel del arco aórtico con extremo proximal distal a la arteria carótida común izquierda y su extremo distal se ubica a la altura del disco intervertebral T9. No se observan focos de endofuga. Existe superposición del stent en el origen de la arteria subclavia izquierda Tronco de la arteria pulmonar de 24 mm de diámetro. Corazón de tamaño normal. Pulmones adecuadamente insuflados, con áreas en vidrio esmerilado en los segmentos posteriores en relación al decúbito. No se observan imágenes de condensación. Linfonodos mediastínicos de tamaño normal. Superficies pleurales y pericardio sin alteraciones. Árbol traqueo-bronquial principal permeable. Esqueleto torácico sin lesiones.
IMPRESIÓN DIAGNÓSTICA: Dado antecedente clinico, Endoprotesis en aorta toracica descendente con aorta toracica actualmente sin evidencias de diseccion, ni signos de complicación del stent.